Descripción de hallazgos: Árbol traqueo-bronquial principal permeable. Leve engrosamiento reticular periférico y vidrio esmerilado en zonas posteriores de lóbulos inferiores, con algunas bronquiectasias y bonquiolectasias cilíndricas. No se observa panalización. Foco de condensación con centro en vidrio esmerilado en el segmento superior del lóbulo inferior derecho, que produce leve retracción de la cisura mayor. Nódulo pulmonar sólido de 7 mm ubicado en segmento basal anteromedial del LII (imagen 209) y dos imágenes nodulares con centro lúcido, subpleurales, de hasta 7 mm en el segmento basal lateral del LII. (imágenes 222 y 263). Dos focos de relleno alveolar en el segmento basal posterior derecho. Superficies pleurales y pericardio sin alteraciones. Corazón de tamaño normal. Ateromatosis coronaria. Leve dilatación de la aorta ascendente, mide 41 mm. Arteria pulmonar de calibre normal Resto de vasos mediastínicos de calibre conservado. Placas calcificadas en arco aórtico, aorta descendente y en origen de vasos supraaórticos. Linfonodos mediastínicos prominentes. No se observan adenopatías mediastínicas ni hiliares. Adenopatía axilar izquierda de 11 mm en eje corto, con respeto de hilio graso, inespecífico. Esqueleto torácico sin lesiones óseas de aspecto agresivo. Espondilosis dorsal.
Impresión diagnóstica: Enfermedad pulmonar difusa fibrosante, que plantea el diagnóstico de neumonía intersticial no específica. Pequeños focos de condensación derechos que pueden corresponder a un compromiso infeccioso sobreagregado o neumonía organizada. Leve dilatación de la aorta ascendente. Ateromatosis aortocoronaria y de vasos supra aórticos.